Informe de TC de tórax
Descripción de hallazgos: Árbol tráqueo-bronquial principal permeable. Grandes vasos mediastínicos permeables, de trayecto y calibre normal. Pulmones bien insuflados, sin sombras de condensación ni nódulos. Escasas opacidades lineales subpleurales en el segmento anterior del lóbulo superior izquierdo y la língula secundario a radioterapia. No se observa derrame pleural. No se observa linfonodos mediastínicos aumentados de tamaño. Corazón de tamaño normal.
Impresión: Examen sin hallazgos significativos..